INFORME DE TC DE TÓRAX

HALLAZGOS:
Árbol traqueobronquial principal permeable. Opacidad reticulares y bronquiectasias- bronquiolectasias por tracción bilaterales, de distribución heterogénea y predominio subpleural, con gradiente ápico basal. Se asocia a vidrio esmerilado difuso bilateral, que compromete las áreas de fibrosis. Panalización en el lóbulo medio, língula y segmentos basales de ambos lóbulos inferiores, la mayoria subpleurales. Nódulo pulmonar sólido de 6 mm en el segmento apical del LSD (imagen 77). No se observan focos de condensación. Sin derrame pleural ni engrosamientos pleurales. Aorta torácica de calibre normal. Ateromatosis cálcica aórtica y de vasos supraaórticos. El tronco de la arteria pulmonar mide 34 mm. Corazón de tamaño normal, sin derrame pericárdico. Calcificación del anillo mitral. Adenopatías paratraqueal superior izquierda, subaórtica y paratraqueal inferior derecha de hasta 10 mm. Aumento de tamaño del lóbulo tiroideo izquierdo. Esqueleto óseo torácico con densidad disminuida forma difusa, con fractura por aplastamiento del cuerpo vertebral L1 y L2. Múltiples lesiones hipodensas hepáticas (al menos 7).

IMPRESIÓN:
Enfermedad pulmonar difusa con elementos de fibrosis, con patrón UIP. Dilatación del tronco de la arteria pulmonar. Nódulo pulmonar del LSD indeterminado. Fractura por aplastamiento de L1 y L2. Lesiones hepáticas hipodensas, de naturaleza indeterminada.